Hallazgos: Árbol traqueobronquial principal permeable. Engrosamiento de las peribronquiales hacia los lóbulos inferiores, asociado a opacidades en vidrio esmerilado, más confluentes hacia los segmentos basales, mayor a derecha. No se observan focos de condensación o nódulos de aspecto sospechoso. Leve derrame pleural derecho. Opacidades parenquimatosas de aspecto atelectásico basal bilateral. Corazón de tamaño normal. No se observa derrame pericárdico. Grandes vasos mediastínicos de trayecto y calibre conservados. Leve tortuosidad de la aorta descendente. Ateromatosis aórtica. No se observa linfonodos mediastínicos, hiliares ni supraclaviculares aumentado de tamaño. Linfonodo paracardíaco de 6 mm de diámetro en su eje menor. Sonda de enteral con extremo distal avanzado hacia estomago. Esqueleto torácico sin lesiones traumáticas ni infiltrativas.
Impresión: Atelectasias basales bilaterales leves. Leve derrame pleural derecho. Ateromatosis aórtica.